TC de tórax

Hallazgos:
Árbol traqueo-bronquial principal permeable. Escasas secreciones en bronquio principal derecho. No observo imágenes de condensación ni nódulos sospechosos. Superficies pleurales y pericardio sin alteraciones. Corazón de tamaño normal. Grandes vasos mediastínicos de trayecto y calibre normal. El tronco de la arteria pulmonar mide 27 mm. No se observan linfonodos mediastínicos aumentados de tamaño. Adenopatía axilar derecha de 16 mm. Esqueleto torácico sin lesiones de aspecto agresivo.

Impresión:
Estudio sin signos de compromiso intersticial pulmonar. Adenopatía axilar derecha, inespecífica. De estimarse necesario considerar evaluar con ecografía.